Tomografía computada de tórax
Hallazgos: Examen técnicamente adecuado, con contraste óptimo a nivel de arteria pulmonar y ramas principales. No se observan defectos de llene sugerentes de trombos. Arteria pulmonar a nivel de la bifurcación de calibre normal, mide 25 mm. Cámaras cardiacas de tamaño normal, sin desviación septal. Relación VD/VI menor a 1. Moderado a severo derrame pericárdico, con espesor de hasta 22 mm. Árbol tráqueo-bronquial principal permeable. Aorta ascendente mide 28 mm. Focos de condensación bibasales y atelectasia parcial del lóbulo inferior izquierdo. Leve derrame pleural bilateral. Linfonodos mediastínicos de tamaño normal. Engrosamiento de suprarrenal izquierda, difuso.
Impresión: Examen negativo para tromboembolismo pulmonar. Focos de condensación y atelectasia bibasales, con mayor compromiso a izquierda. Moderado a severo derrame pericárdico. Leve derrame pleural bilateral.